TC de tórax
Hallazgos: Adecuado contraste de la arteria pulmonar y sus ramas, no se identifica defectos de llene sugerentes de trombos. Tronco de la arteria pulmonar de calibre normal. Cámaras cardíacas de tamaño normal, no se observa derrame pericárdico. Aorta torácica permeable y de calibre normal. No se observaron adenopatías ni derrame pleural. Vía aérea principal permeable. Bandas atelectásicas bibasales. No se observa condensaciones. Opacidad focal nodular poligonal en el segmento apical del lóbulo superior derecho, que mide 12 mm en su eje mayor en el plano coronal, asociada a leve del parénquima adyacente y con tenue calcificación central. Sin lesiones óseas de carácter agresivo. Lesiones focales hepáticas múltiples de aspecto quístico. Imagen nodular axilar derecha de 10 mm sólida, inespecífica.
Impresión: Sin evidencias de tromboembolismo pulmonar. Opacidad pulmonar focal apical derecha.